HALLAZGOS: Árbol traqueo-bronquial principal permeable. En traquea proximal se observa una zona de menor calibre (15 mm) sin variación con respecto a control previo. Pulmones adecuadamente insuflados, sin imágenes de condensación ni nódulos. Opacidades en vidrio esmerilado y reticulo intralobulillar, asociados a bronquiolectasias por tracción de predominio periférico, principalmente en lóbulos superiores y segmentos superiores de lóbulos inferiores, de leve mayor cuantía comparado con examen previo. Imagen quistica de 22 mm en segmento basal posterior del LII, sin cambios. Enfisema paraseptal de ambos lóbulos superiores. Superficies pleurales sin alteraciones. Corazón de tamaño normal. Pericardio sin alteraciones. Grandes vasos mediastínicos de trayecto y calibre normales. Calcificaciones aorticas y coronarias. No se observan linfonodos mediastínicos aumentados de tamaño. Esqueleto torácico sin lesiones.
IMPRESIÓN: Enfermedad pulmonar difusa con elementos de fibrosis, con patrón no típico de UIP. Si bien puede corresponder a DIP, se pueden considerar otras posibilidades en el diagnóstico diferencial : NSIP fibrosa, alveolitis extrínseca. UIP atípica.